Informe de TC de tórax
Descripción de hallazgos: Tráquea y bronquios permeables. Secreciones en bronquio interlobar derecho. Tráquea de aspecto en vaina de sable. Leve enfisema centrolobulillar en ambos lóbulos superiores. No se identifican lesiones nodulares pulmonares ni áreas de condensación. Superficies pleurales normales. Corazón de tamaño normal. Arteria pulmonar de calibre conservado. Aorta de calibre normal, elongada, con placas de ateroma calcificadas en el cayado. Vena cava superior y troncos vasculares supraaórticos de calibres normales. No se identifican adenopatías mediastínicas ni axilares. Pared torácica sin lesiones. No se identifican lesiones óseas destructivas. Cambios degenerativos de la columna dorsal.
Impresión: Control Ca de laringe. Examen sin evidencia de compromiso metastásico por su enfermedad base. Leve enfisema centrolobulillar en ambos lóbulos superiores. Ateromatosis aórtica